Hallazgos: Examen técnicamente adecuado, con buena opacificación de la arteria pulmonar y sus ramas. Se observan defectos de llene en el árbol arterial pulmonar compatibles con trombos en ramas segmentarias y subsegmentarias para el lóbulo inferior derecho. Tronco de la arteria pulmonar de 25 mm de diámetro. Cámaras cardíacas de tamaño conservado, con relación VD/VI < 1. Grandes vasos mediastínicos sin alteraciones. Adenopatías supraclaviculares, hiliares izquierdas y mediastínicas, la mayor paraaórtica de 26 mm de diámetro menor. Adenopatías retroperitoneales y omentales. Superficies pleurales y pericardio sin alteraciones. Árbol traqueo-bronquial principal permeable. Enfisema paraseptal leve. En el segmento basal posterior izquierdo se identifica un nódulo de 25 mm que contacta la pleura. Opacidades en vidrio esmerilado en el lóbulo inferior izquierdo. Banda atelectásica en lóbulo medio y língula. Esqueleto torácico sin lesiones traumáticas ni infiltrativas evidentes.
Impresión: Signos de tromboembolismo pulmonar agudo sin sobrecarga ventricular derecha. Nódulo pulmonar de aspecto neoplásico y opacidades en vidrio esmerilado izquierdos que pueden corresponder a compromiso inflamatorio-infeccioso. Adenopatías supraclaviculares, mediastínicas, hiliares, retroperitoneales y omentales.